Hallazgos:
Vía aérea principal permeable. En este control se observa leve disminución de la extensión del compromiso pulmonar multifocal, el que actualmente corresponde casi exclusivamente vidrio esmerilado, sólo pequeños focos de condensación periféricos en el segmento basal anterior del lóbulo inferior derecho. Persiste dilatación bronquial cilíndrica asociada, mayor en las bases. Derrame pleural bilateral leve, de similar cuantía. No se observa neumotórax. Aumento de tamaño de la glándula tiroides. Grandes vasos mediastínicos con dilatación de la arteria pulmonar hasta 32 mm. Calcificaciones parietales aórticas y en troncos supraaórticos. Corazón sin cambios, mínimo derrame pericárdico. No se observaron adenopatías y lesiones óseas de carácter agresivo.

Impresión:
Leve disminución del compromiso pulmonar multifocal. Resto del examen sin variaciones significativas.